Tomografía computada de tórax

Hallazgos:
Árbol tráqueo bronquial principal permeable. No se observa focos de condensación. Atelectasia parcial cicatricial del lóbulo inferior derecho. Nódulo subsólido en el lóbulo superior izquierdo de 7 mm, sin cambios (Imagen 86). Otros nódulos menores de 4 mm, sin cambios respecto a estudio previo. Superficies pleurales y pericardio sin alteraciones. Corazón de tamaño normal. Grandes vasos mediastínicos de calibre y trayecto habituales. Placas ateromatosas calcificadas en aorta, troncos supra aórticos y arterias coronarias. No se identifican linfonodos mediastinos mayores a 10 mm. Esqueleto torácico sin lesiones traumáticas ni destructivas. Calcificaciones puntiformes pancreáticas, sin cambios.

Impresión:
Nódulo subsólido en el lóbulo superior izquierdo, sin cambios respecto a estudio previo. Ateromatosis cálcica en aorta, troncos supraaorticos y arterias coronarias.